INFORME DE TC DE TÓRAX

HALLAZGOS:
Tráquea y bronquios de calibre normal, permeables, de paredes engrosadas, con algunas secreciones en el bronquio fuente izquierdo. Moderado enfisema pulmonar de distribución paraseptal y centrolobulillar de predominio en lóbulos superiores. Área de engrosamiento parietal del enfisema paraseptal y pequeños focos de relleno alveolar periféricos en el segmento anterior del lóbulo superior izquierdo, no presentes en examen previo. No se identifica nódulos pulmonares mayores de 5 mm. No hay evidencia de derrame pleural. Superficies pleurales lisas. Corazón de tamaño normal. No se observa derrame pericárdico. Calcificaciones en arterias coronarias y en el plano valvular aórtico. Conglomerado de adenopatías hiliares y mediastínicas, con epicentro en el hilio pulmonar izquierdo, compromete los grupos paratraqueales derechos superior e inferior, retrotraqueal, subaórtico, paratraqueal inferior izquierdo y prevascular, mide aproximadamente 11,1 x 10,5 cm en sus mayores dimensiones en el plano axial. Además hay algunas adenopatías cervicales inferiores bilaterales, en cadena mamaria interna izquierda, paracardíacas derechas y en el hilio derecho, las mayores cervicales inferiores derechas hasta 33 mm. El conglomerado de adenopatías previamente descrito amputa las estructuras broncovasculares para el lóbulo superior izquierdo, la vena pulmonar superior izquierda, engloba la arteria principal pulmonar izquierda, así como el bronquio fuente izquierdo, contacta el arco aórtico y la tráquea y comprime las venas cava superior y yugular interna izquierda las que se encuentran permeables, aunque la vena cava superior tiene flujo filiforme. Dilatación de arterias bronquiales, se dirigen principalmente al hilio izquierdo, la mayor desde la aorta descendente, mide 3,5 mm. Aorta de calibre normal, con placas de ateroma parcialmente calcificadas, algunas hipodensas de superficie ulcera en la aorta descendente. Alteración difusa de la densidad ósea, predominantemente con lesiones hipodensas, algunas destruyendo la superficie cortical.

IMPRESIÓN DIAGNÓSTICA:
Conglomerado de adenopatías hiliares izquierdas mediastínicas, de aspecto neoplásico, con las características descritas, puede corresponder a una lesión pulmonar central izquierda primaria. Adenopatías cervicales inferiores, mamaria es internas izquierdas e hiliares derechas. Pequeños focos de relleno alveolar en el lóbulo superior izquierdo, inespecíficos, no presentes en examen previo. Ateromatosis aortocoronaria, con placas de aspecto vulnerable en aorta descendente. Alteración ósea difusa, que puede ser de origen secundario.